INFORME DE TC DE TÓRAX

HALLAZGOS:
Tubo traqueal bien situado. Traquea y bronquios permeables y de calibre normal. Enfisema centro lobulillar. Condensaciones en segmentos posteriores del lóbulo inferior izquierdo asociado a leve derrame pleural. Condensación de gran parte de lóbulo inferior izquierdo con leve derrame pleural. Grandes vasos de configuración y calibre normal. Corazón de tamaño normal. Leve derrame pericárdico. Linfonodos mediastínicos normales. Sonda enteral avanza hacia el abdomen.

IMPRESIÓN:
Condensación de lóbulos inferiores mayor a izquierda. Leve derrame pleural izquierdo. Secreciones en los bronquios para el lóbulo inferior izquierdo. Enfisema pulmonar. Leve derrame pericárdico.